Hallazgos: Árbol tráqueo-bronquial principal permeable. Grandes vasos mediastínicos de trayecto y calibre normal. Pulmones bien insuflados, sin imágenes de condensación. Se comparan los nódulos descritos en examen previo, los cuales no presentan cambios. No se observan nuevos nódulos. No se observa derrame pleural. No se observa linfonodos mediastínicos aumentados de tamaño. Corazón de tamaño normal.
Impresión: Nódulos pulmonares sin cambios con respecto a examen previo.